Informe de TC de tórax
Descripción de hallazgos: Árbol traqueo-bronquial principal permeable. Pulmones sin imágenes de condensación. Nódulos pulmonares sólidos bilaterales de distribución aleatoria, con centro hipodenso, posiblemente necrótico. A derecha el de mayor tamaño mide 16 mm, ubicado en el segmento anterior del lóbulo superior y a izquierda el mayor mide 19 mm, ubicado en el segmento basal posterior del lóbulo inferior. Tenue opacidad en vidrio esmerilado en el segmento basal posterior del lóbulo inferior izquierdo. Superficies pleurales y pericardio sin alteraciones. Corazón de tamaño normal. Grandes vasos mediastínicos de calibre normal. Ateromatosis cálcica aórtica. Linfonodos cervicales inferiores izquierdos hasta de 13 mm. No se observan linfonodos mediastínicos aumentados de tamaño. Lesión focal ósea expansiva de aproximadamente 16 mm, con leve remodelación endostal, sin reacción perióstica y con pequeño rasgo de fractura en el arco posterior de la 9na costilla derecha. Tiroides aumentado de tamaño, con múltiples nódulos, el mayor de ellos a derecha de 25 mm.
Impresión diagnóstica: Nódulos pulmonares bilaterales, compatibles con implantes secundarios. Pequeño foco de vidrio esmerilado en el lóbulo inferior derecho, que puede ser origen inflamatorio o hemorrágico. Ateromatosis cálcica aórtica. Bocio nodular. Adenopatía cervical baja izquierda. Lesión costal derecha que puede corresponder a implante secundario.